TC de tórax
Hallazgos: Árbol traqueo-bronquial principal permeable. Parénquima pulmonar sin imágenes de condensación. Pequeño nódulo de 4 mm en segmento basal posterior del LII, sin cambios desde el año 2013. Pequeño nódulo calcificado en el lóbulo superior derecho, sin cambios. Corazón de tamaño normal. No se observa derrame pericárdico. Grandes vasos mediastínicos de trayecto y calibre normales No se observan linfonodos mediastínicos aumentados de tamaño. No se observa derrame pleural. Esqueleto torácico sin lesiones óseas destructivas.
Impresión: Examen sin hallazgos sugerentes de diseminación de su enfermedad en el tórax.